TC de tórax
Hallazgos: Árbol traqueo-bronquial principal permeable. No se observan imágenes de condensación ni nódulos sospechosos. Superficie pleural y pericardio sin alteraciones. Grandes vasos mediastínicos de calibre y trayecto normales. Corazón de tamaño normal. No se identifican linfonodos mediastínicos mayores 10 mm. Esqueleto torácico sin lesiones de aspecto infiltrativo ni destructivas evidentes.
Impresión: Examen sin evidencia de diseminación torácica.